TOMOGRAFÍA COMPUTADA DE TÓRAX

HALLAZGOS:
Árbol traqueo-bronquial principal permeable. Secreciones traqueales. Persiste el foco de condensación peribroncovascular de márgenes irregulares en el segmento superior del lóbulo inferior derecho, asociado a impactaciones mucosas, algunas bronquiectasias y nódulos satélite, no presenta cambios significativos. Atelectasia cicatricial parcial del lóbulo superior derecho. No han aparecido otros nódulos. No se observa derrame pleural. Cisura accesoria en el lóbulo inferior derecho, como variante anatómica. Leve enfisema pulmonar centroacinar. Corazón de tamaño normal. Mínimo derrame pericárdico. Grandes vasos mediastínicos permeables. Ateromatosis aórtica. No se identificaron adenopatías hiliares ni mediastínicas. Reservorio de quimioterapia subcutáneo pectoral derecho, con extremo de catéter en vena cava superior Nódulo tiroideo izquierdo hipodenso, de aproximadamente 8 mm. Lesión deltoidea izquierda de estirpe lipomatosa. No se observa lesiones óseas traumáticas ni destructivas.

IMPRESIÓN:
Mínimo derrame pericárdico. Resto del examen sin cambios significativos.